Tomografía computada de tórax
Hallazgos: Árbol traqueo bronquial principal permeable. Persisten opacidades en vidrio esmerilado pulmonares bilaterales, con áreas de condensación, de predominio peribronquial y de distribución parcheada, de leve menor cuantía que en examen previo. Algunas áreas de vidrio esmerilado se asocian a densidades lineales, áreas de retracción el parénquima adyacente y pequeñas bronquiolectasias, lo que sugiere cambios fibróticos. Las imágenes nodulares bilaterales persisten de similar tamaño, destacando una opacidad nodular de límites poco definidos y bordes espiculados en el segmento basal posterior del LII, de 12 milímetros. Superficies pleurales y pericardio sin alteraciones. Corazón de tamaño normal. Grandes vasos mediastínicos de trayecto y calibre normales. Algunas placas de ateroma calcificadas en aorta descendente. Linfonodos mediastínicos sin cambios. Esqueleto torácico sin lesiones traumáticas ni infiltrativas evidentes. Pequeño quiste hepático simple de 5 mm en el domo hepático.
Impresión diagnóstica: Leve disminución de las opacidades en vidrio esmerilado y condensaciones bilaterales. Resto del examen sin cambios significativos.